TC DE TÓRAX

DESCRIPCIÓN DE HALLAZGOS:
Árbol traqueo-bronquial principal permeable. Pulmones adecuadamente insuflados, sin imágenes de condensación. No se observan nódulos mayores de 5 mm. No han aparecido nuevos nódulos pulmonares. Engrosamiento pleuro-pulmonar en ápices pulmonares, sin cambios. Tenues opacidades lineales subpleurales en porciones declives, posiblemente por hipo ventilación. Se ha retirado el electrodo ventricular derecho, el cual el control actual contacta su pared apical. Leve derrame pericárdico, con un espesor máximo de 3 mm, de similar cuantía. Ya no se observa derrame pleural. No se identifica neumotórax. Corazón de tamaño normal. Grandes vasos mediastínicos de trayecto y calibre normales. Ateromatosis calcificada en arco aórtico. No se aprecian linfonodos mediastínicos aumentados de tamaño. Hernia hiatal por deslizamiento.

IMPRESIÓN:
Control de electrodo de marcapasos, el cual en estudio actual contacta la pared apical del ventrículo derecho. Asocia la presencia de leve derrame pericárdico, de similar cuantía con respecto estudio previo. Resto del examen sin cambios significativos.